Tomografía computada de tórax
Hallazgos: Adecuado contraste de la arteria pulmonar y sus ramas principales. Imagen hipodensa lineal fina en la bifurcación de la rama para el segmento basal posterior del lóbulo inferior derecho. El tronco de la arteria pulmonar está aumentado de calibre hasta 39 mm, así como sus ramas lobares, las ramas distales presentan abrupta disminución de calibre. Corazón aumentado de tamaño con crecimiento de las cámaras derechas y la aurícula izquierda; relación VD/VI mayor de 1. Calcificación del anillo mitral y de las arterias coronarias. Derrame pericárdico leve. No se observa adenopatías mediastínicas, hiliares ni axilares. Tiroides heterogénea, con un nódulo hipodenso en el lóbulo derecho de 13 mm. Aorta torácica de calibre normal, permeable, con placas de ateroma parcialmente calcificadas, así como en los troncos supraaórticos. No se observa hematomas parietales ni flap de disección. Derrame pleural laminar bilateral. Vía aérea principal permeable. No se observa focos de condensación. No se observa nódulos sospechosos. Tenue patrón de atenuación en mosaico pulmonar bilateral. Opacidades lineales e irregulares subpleurales en lóbulo medio y lóbulo inferior derecho, inespecíficas. Atelectasias subsegmentarias basales izquierdas. Esqueleto torácico sin lesiones infiltrativas. Secuelas de fracturas costales anteriores bilaterales. Acentuados cambios degenerativos en columna dorsal.
Impresión: Signos de hipertensión pulmonar, con imagen sugerente de TEP crónico en el lóbulo inferior derecho. Cardiomegalia. Leve derrame pericárdico y derrame pleural laminar bilateral. Ateromatosis aortocoronaria y de troncos supraaórticos.